TOMOGRAFÍA COMPUTADA DE TÓRAX
HALLAZGOS: Árbol traqueo-bronquial principal permeable. No observo focos de condensación. Pequeños nódulos pulmonares de hasta 4 mm, sin cambios en los controles. Las imágenes quísticas del lóbulo superior izquierdo no presentan variaciones. Pequeña atelectasia basal subsegmentaria izquierda. No observo derrame pleural. No observo engrosamientos pleurales. Corazón de tamaño normal. No observo derrame pericárdico ni engrosamientos. Grandes vasos mediastínicos de trayecto y calibre normales. No observo linfonodos mediastínicos ni hiliares aumentados de tamaño. Esqueleto torácico sin lesiones óseas traumáticas ni destructivas evidentes.
IMPRESIÓN: Control de cáncer de colon, sin cambios significativos respecto a examen previo.